Tomografía computada de tórax

Hallazgos:
Aorta torácica de calibre y trayecto conservados en todos sus segmentos, no se identifican zonas de estenosis, aneurismas, hematomas ni flap de disección. Troncos supraaórticos, origen de las arterias coronarias, arteria mesentérica superior, tronco celíaco y arterias renales permeables en sus porciones visibles. Tronco de la arteria pulmonar de 22 mm de diámetro, permeable, así como sus ramas principales. Corazón de tamaño normal. Linfonodos mediastinicos parcialmente calcificados. No se observa adenopatías. No se observa derrame pleural ni pericárdico. Árbol traqueo-bronquial principal permeable. No se observa imágenes de condensación, vidrio esmerilado ni nódulos pulmonares de carácter sospechoso. Opacidades lineales subpleurales en el lóbulo inferior derecho, inespecíficas. Esqueleto torácico sin evidencia de lesiones traumáticas ni destructivas. Disminución difusa de la densidad hepática.

Impresión:
Examen sin evidencias de lesión aórtica aguda ni signos de neumonía. Esteatosis hepática difusa.